Descripción de hallazgos:
Árbol traqueo-bronquial principal permeable. Leve enfisema mayor en ápices pulmonares, de predominio paraseptal. Sin imágenes de condensación. Cambios cicatriciales apicales bilaterales con granulomas calcificados en el lado derecho. En segmento basal anterior lóbulo inferior derecho se observa nódulo calcificado de 3 mm (imagen 127), de aspecto granulomatoso. Superficies pleurales y pericardio sin alteraciones. Corazón de tamaño normal. Aorta torácica de calibre conservado con placas de ateroma. Dilatación de aorta abdominal visible con diámetro de hasta 43 mm. Resto grandes vasos mediastínicos de trayecto y calibre normales. No se observan linfonodos mediastínicos aumentados de tamaño. Linfonodos axilares bilaterales no mayores de 8 mm Leve bocio tiroideo Esqueleto torácico sin lesiones traumáticas ni líticas

Impresión diagnóstica:
Enfisema pulmonar. Ateromatosis aórtica y de sus ramas supra-aórticas. Aneurisma de aorta abdominal.